TC de tórax

Hallazgos:
Tráquea y bronquios principales permeables. Dilatación severa del tronco y las ramas de arteria pulmonar. Pulmones poco insuflados, opacidad periférica de relleno alveolar parcial en segmentos basales del lóbulo inferior derecho. Múltiples opacidades nodulares de entre 5 y 8 mm en el campo pulmonar derecho (imagen 70, 67, 65, 44), no evidentes en estudio previo. Tiroides aumentada de tamaño, en forma difusa. Aorta torácica de calibre normal con calcificación moderada. Moderada calcificación coronaria. Corazón aumentado de tamaño.

Impresión:
Bocio. Opacidades pulmonares parenquimatosas no evidentes en estudio previo, una en la periferia del lóbulo inferior derecho y varias opacidades nodulares en el campo derecho. Signos de hipertensión pulmonar. Ateromatosis aórtica y coronaria.